Hallazgos:
Árbol tráqueo-bronquial principal permeable. Bronquiectasias cilíndricas de lóbulos superiores. Persiste lesión nodular retráctil en el segmento medial del lóbulo medio descrita previamente, homogénea que no realza, de 28 x 20 x 20 mm en sus ejes mayores, lo que representa disminución de tamaño con respecto a estudio previo. Contacta con la pared torácica anterior que no impresiona estar comprometida, se asocia a atelectasia subsegmentaria del segmento medial del lóbulo medio. Se observa una opacidad de relleno alveolar nodular en el segmento anterior del lóbulo superior izquierdo que mide 35 x 24 mm, con broncograma aéreo, la que no evidente en estudio previo. Enfisema centrolobulillar leve. Leve retículo intralobulillar en ambos lóbulos inferiores, asociado a bronquiectasias cilíndricas en el lóbulo inferior izquierdo, que no ha progresado. Corazón de tamaño normal. Pericardio sin alteraciones. Pleura sin alteraciones. Grandes vasos mediastínicos de trayecto y calibre normal. No se observa linfonodos mediastínicos aumentados de tamaño. Esqueleto óseo sin lesiones.

Impresión diagnóstica:
Lesión nodular persistente en el lóbulo medio, de menor tamaño en estudio previo, nueva lesión nodular en lóbulo superior izquierdo, plantean diagnóstico diferencial de neumonía organizada vs lesión neoplásica, se sugiere controlar o bien caracterizar con PET CT. Alteración pulmonar intersticial de predominio basal, estable. Leve enfisema pulmonar.